Tomografía computada de tórax

Hallazgos:
Persisten los nódulos pulmonares visibles en estudio previo. De los nódulos medidos anteriormente el nódulo de 13 mm ubicado en el segmento posterior del lóbulo superior derecho actualmente mide 12 mm. El nódulo del segmento superior del lóbulo inferior derecho que medía 12 mm actualmente mide 11. Un nódulo del lóbulo medio que medía 1.6 cm, actualmente mide 1.5. El nódulo de 2.4 cm ubicado en la língula actualmente mide 2 cm. El pequeño nódulo del segmento ápico posterior del lóbulo superior izquierdo que medía 7 mm no ha variado de tamaño. Se ha hecho evidente un compromiso intersticial en el parénquima que se manifiesta como aumento de densidad en vidrio esmerilado, opacidades lineales periféricas y algunos focos de relleno alveolar también periféricas. Grandes vasos de configuración y calibre conservado. Ateromatosis aórtica. Corazón de tamaño normal. Adenopatía prevascular de 19 x 11 mm. Glándulas suprarrenales normales.

Impresión:
Leve disminución de tamaño de nódulos pulmonares descritos en exámenes previos. No se observa aparición de otros nódulos. Adenopatía mediastínica sin variaciones significativas. Signos de enfermedad intersticial que puede ser manifestación de toxicidad a la quimioterapia.